Informe de TC de tórax
Hallazgos: Tráquea y bronquios fuentes permeables. Moderado derrame pleural izquierdo y leve a derecha. Atelectasia del lóbulo inferior y del segmento posterior del lóbulo superior a izquierda. No se observa neumotórax. Grandes vasos mediastínicos de calibre conservado, con extensas placas de ateroma calcificadas parietales aórticas. Corazón de tamaño normal. Extensas calcificaciones en arterias coronarias. Severo derrame pericárdico, con un espesor mayor de aproximadamente 5 cm. Linfonodos mediastínicos, hiliares y supraclaviculares bilaterales levemente aumentados de tamaño.
Impresión diagnóstica: Severo derrame pericárdico. Moderado derrame pleural izquierdo y leve a derecha. Atelectasia del lóbulo inferior y parte del lóbulo superior a izquierda. Extensa ateromatosis cálcica aorto-coronaria. Linfonodos mediastínicos levemente aumentados de tamaño.